Tomografía computada de tórax
Hallazgos: Pseudoaneurisma retroesternal de 30 x 56 x 37mm que está en relación a puete aortico - coronaria derecha, con un cuello de aproximadamente 1mm, y que está en estrecha relación con electrodo epipericárdico adyacente. Ateromatosis cálcica de ambas coronarias. Cambios postquirúrgicos retroesternales y de cirugía de re-vascularización miocárdica, con alambres de esternotomía indemnes. Corazón aumentado de tamaño. Imagen sugerente de trombo en la orejuela de la aurícula derecha. Árbol tráqueo-bronquial principal permeable. Grandes vasos mediastínicos de trayecto y calibre normal. Pulmones bien insuflados, con algunas bandas atelectásicas bibasales, del lóbulo medio y de la língula. No se observan imágenes de condensación ni nódulos. Quiste aéreo de 15mm basal posterior izquierdo. Engrosamiento septal liso de predominio en el lóbulo medio y en lóbulo inferior derecho No se observa derrame pleural. Linfonodos mediastínicos de tamaño y morfología normales.
Impresión: Pseudoaneurisma retroesternal que está en relación a puente aorto-coronaria derecha Trombo en la orejuela de la aurícula derecha. Engrosamiento septal liso del lóbulo medio e inferior derecho, compatible con edema pulmonar